Informe de TC de tórax

Hallazgos:
Tráquea y bronquios de calibre normal, permeables. Aumento significativo de tamaño del nódulo pulmonar en el segmento posterior del lóbulo superior derecho, que actualmente mide 6 mm y presenta un volumen determinado por método semiautomático de 0,108 ml (imagen 114, antes de 3 mm y volumen de 0,019ml). Leve incremento de tamaño del nódulo en segmento apical del lóbulo superior derecho, que actualmente mide 4 mm (imagen 48, antes de 3 mm). Se ha hecho evidente un nódulo en segmento lingular inferior de 3 mm (imagen 175), identificándose un nódulo puntiforme en estudio previo. Los nódulos derechos descritos previamente eran puntiformes en estudio del 2018. Granulomas calcificados pulmonares izquierdos. No se han agregado imágenes de condensación. No se observa derrame pleural. Pericardio sin alteraciones. Corazón de tamaño normal. Calcificaciones coronarias sin variación. Arteria pulmonar de calibre normal, persistiendo un pequeño trombo residual lineal en la rama para el lóbulo inferior izquierdo. Aorta de calibre y trayecto normales, con placas de ateroma parcialmente calcificadas en las paredes, al igual que en troncos vasculares supraaórticos. No se identifican adenopatías en mediastino. Pequeño linfonodo paraaórtico derecho de 6 mm, que muestra discreto aumento de tamaño. Catéter de quimioterapia yugular derecho con extremo distal en la unión cavo atrial. No se han agregado lesiones óseas infiltrativas. Cambios degenerativos de la columna dorsal. Cambios cicatriciales en la pared torácica anterior derecha.

Impresión:
Incremento de tamaño de los pequeños nódulos pulmonares. En particular el nódulo del segmento posterior del lóbulo superior derecho ha duplicado su tamaño y volumen, lo que sugiere un posible origen secundario. Ateromatosis aortocoronaria. Resto sin cambios.